HALLAZGOS:
Tráquea y bronquios principales permeables. Pequeño traqueocele posterolateral derecho. Pequeñas opacidades nodulares en vidrio esmerilado en el segmento anterior del lóbulo superior izquierdo (imagen 73) y en el segmento basal posterior del lóbulo inferior derecho (imagen 184). Bronquiectasias varicosas en el segmento ápico-posterior del lóbulo superior del izquierdo y lingular inferior. Atelectasia en banda en el segmento medial del lóbulo medio. Trazas de enfisema centroacinar. No se observan focos de condensación. Pequeños nódulos calcificados a derecha, benignos. No se observa derrame pleural ni pericárdico. Corazón de tamaño normal. Calcificaciones coronarias. Grandes vasos mediastínicos permeables y de calibre conservado. Placas de ateroma mixtas aórticas y del tronco braquiocefálico, sin estenosis significativa. Pequeño nódulo mamario derecho de 7 mm. No se observan linfonodos mediastínicos, hiliares ni axilares aumentados de tamaño. Esqueleto torácico sin lesiones de aspecto agresivo.

IMPRESIÓN:
Pequeñas opacidades nodulares en vidrio esmerilado aisladas, de aspecto inflamatorio - infeccioso. Bronquiectasias pulmonares izquierdas. Leve enfisema pulmonar. Ateromatosis aortocoronaria y supraaórtica. Nódulo mamario derecho.